Hallazgos:
Vía aérea principal permeable. No se observa focos de condensación. Pequeño nódulo de 4 mm en el segmento basal lateral del lóbulo inferior izquierdo (200), que no ha variado respecto a imágenes de las bases pulmonares de tomografía de abdomen de abril de 2020. Bandas parenquimatosas en el pulmón derecho y en el lóbulo inferior izquierdo, de aspecto atelectásico. Líquido pleural laminar bilateral. Grandes vasos mediastínicos de calibre conservado. Corazón de tamaño normal, no se observa derrame pericárdico. Muy pequeña lesión hipodensa en relación a la cortical del quinto arco costal anterior derecho, inespecífica. Pseudoarticulación en la apófisis espinosa de T1. Leve dilatación de venas adyacentes a la unión gastroesofágica.

Impresión diagnóstica:
Pequeño nódulo pulmonar basal izquierdo, de naturaleza indeterminada.